TOMOGRAFÍA COMPUTADA DE TÓRAX

DESCRIPCIÓN DE HALLAZGOS:
Tráquea y bronquios principales permeables. Bandas parenquimatosas densas de pequeño tamaño a nivel del lóbulo medio, y una de mayor tamaño en la periferia del segmento basal lateral derecho, esta última asociada a una bronquiectasia para-cicatricial aislada. No observo otras imágenes de bronquiectasias. No observo áreas de condensación parenquimatosa. Pequeño nódulo aplanado de 4 mm en el segmento anterior del lóbulo superior izquierdo. No observo derrame pleural ni neumotórax. En el mediastino no se demuestra adenopatías, estructuras vasculares mediastínicas de calibre normal. Corazón de tamaño normal. No observo alteraciones pericárdicas. Linfonodo paracardiaco derecho parcialmente calcificado. En los cortes que incluyen abdomen llama la atención la presencia de una imagen hiperdensa calicilar renal izquierda, de 7 mm.

IMPRESIÓN:
Pequeño nódulo pulmonar del lóbulo superior izquierdo de aspecto benigno. Cicatriz lineal parenquimatosa del lóbulo inferior derecho, asociada a bronquiectasia paracicatricial aislada. Litiasis renal izquierda.